Hallazgos:
Vía aérea principal permeable. No se identifican focos de condensación ni nódulos pulmonares sospechosos. No se observa derrame pleural. Corazón de tamaño normal. Pericardio sin alteraciones. Grandes vasos mediastínicos de calibre conservado. No se aprecian linfonodos mediastínicos aumentado de tamaño. Esqueleto torácico sin evidencia de lesiones agresivas.

Impresión:
Sin evidencia de diseminación torácica de primario conocido.